Hallazgos: Vía aérea principal permeable. Tubo traqueal con extremo distal a 34 mm de la carina. Extensos focos de condensación bilaterales que comprometen todos los lóbulos pulmonares, asociados a opacidades en vidrio esmerilado marginales, que en su conjunto determina un compromiso aproximado de 60 - 70 por ciento del parénquima. Leve derrame pleural bilateral. Corazón de tamaño normal. Pericardio fino. Calcificaciones coronarias. Grandes vasos mediastínicos de trayecto calibre normales. Placas de ateroma cálcicas aórticas. Catéter doble lumen yugular derecho y catéter venoso central yugular derecho con extremo distal en aurícula derecha. Catéter venoso epicutáneo derecho con extremo distal en vena cava superior. No se observan linfonodos mediastínicos aumentados de tamaño. Linfonodo epipericárdico derecho prominente de 9 mm. Sonda enteral con extremo distal infradiafragmático. Nódulo tiroideo derecho con calcificación asociada de 8 mm. Fractura por aplastamiento del cuerpo vertebral L1. No se observa lesiones óseas de aspecto agresivo. Edema del tejido celular subcutáneo de la pared toracoabdominal.
Impresión: Extensa neumonía multifocal. Leve derrame pleural bilateral. Ateromatosis aortocoronaria. Nódulo tiroideo derecho. Fractura por aplastamiento del cuerpo vertebral L1.